Informe de TC de tórax
Hallazgos: Árbol traqueo-bronquial principal permeable. Bronquiectasias varicosas en periferia del segmento superior del LID sin cambios. Pequeños nódulos pulmonares sólidos de 3 mm en el segmento basal lateral del LID (imagen 254) y apicoposterior del LSI (imagen 48), sin cambios desde 2014. No han aparecido nuevos nódulos pulmonares. No se observa focos de condensación. Superficies pleurales y pericárdica sin alteraciones. Corazón de tamaño conservado. Calcificaciones en plano valvular aórtico sin cambios. Tronco de la arteria pulmonar mide 30 mm de diámetro, similar a estudio previo. Restantes grandes vasos mediastínicos de trayecto y calibre normal. Calcificaciones en aorta, coronarias y troncos supra-aórticos. No se observan linfonodos mediastínicos, hiliares ni axilares aumentados de tamaño. Esqueleto torácico sin lesiones de aspecto agresivo. Acuñamiento de cuerpo vertebral C6 sin cambios. Clasificaciones mamarias derechas sin variaciones significativas. Se ha retirado reservorio de quimioterapia pectoral derecho. Resto del estudio no ofrece nuevos hallazgos relevantes que consignar.
Impresión: Sin evidencia de diseminación torácica. Resto sin cambios significativos que consignar.